INFORME DE TC DE TÓRAX
DESCRIPCIÓN DE HALLAZGOS: Árbol traqueo bronquial principal permeable. Pulmones sin imágenes de condensación ni nódulos pulmonares mayores de 4 mm. Superficies pleurales sin alteraciones y pericárdicas sin alteraciones. Corazón de tamaño normal. Grandes vasos mediastínicos de calibre y trayecto normal. Ateromatosis de la aorta descendente. No se observa linfonodos mediastínicos mayores de 10 mm. Presencia de tejido tímico en mediastino anterior. Reservorio subcutáneo pectoral izquierdo con catéter venoso con extremo distal en vena cava superior. Esqueleto torácico sin lesiones traumáticas ni infiltrativas evidentes.
IMPRESIÓN: Sin evidencias de diseminación intratorácica de primario conocido. Ateromatosis aórtica.